Informe de TC de tórax
Hallazgos: Examen técnicamente adecuado, con buena opacificación de la arteria pulmonar y sus ramas. Se observan defectos de llene compatibles con trombos en el centro de la arteria pulmonar derecha, con extensión a la rama para el lóbulo superior hasta su bifurcación. Hay también compromiso de la arteria interlobar y de la rama para el segmento basal lateral derecho, vasos que se encuentran de diámetro aumentado. A izquierda, se observan trombos en la arteria para el lóbulo inferior, con extensión a la porción proximal de las ramas segmentarias basales. La rama para la língula también presenta un trombo que se extiende hacia la rama para el segmento superior, al igual que la rama para el segmento anterior del lóbulo superior del mismo lado. El tronco de la arteria pulmonar es de calibre normal, mide 27 mm. Restantes vasos mediastínicos sin alteraciones. Cámaras cardiacas de tamaño conservado, con relación VD/VI < 1. Pulmones adecuadamente insuflados, sin imágenes de condensación ni atelectasia. No se observan adenopatías mediastínicas, hiliares ni parietales. Superficies pleurales y pericardio sin alteraciones. En el segmento VI hepático se observa parcialmente una lesión focal hipovascular de 18 mm, de naturaleza indeterminada. Esqueleto torácico sin alteraciones significativas que consignar.
Impresión diagnóstica: Signos de tromboembolismo pulmonar bilateral, sin signos de hipertensión pulmonar ni de sobrecarga ventricular derecha.